Tomografía computada de tórax
Descripción de hallazgos: Árbol tráqueo-bronquial principal permeable. Grandes vasos mediastínicos de trayecto y calibre normal. Parenquima pulmonar de densidad normal, no se demostró signos de compromiso insterticial actual, ni sombras de condensación. Nódulo de 2 mm en segmento apical del lóbulo superior derecho. Nódulo de 3 mm en el segmento lateral del lóbulo inferior derecho. Bandas parenquimatosas bibasales No se observa derrame pleural. No se observa linfonodos mediastínicos aumentados de tamaño. Corazón de tamaño normal. Aorta con calcificaciones parietales leve. En cortes abdominales superior se visualiza un probable quiste renal derecho.
Impresión: Nódulos pulmonares de naturaleza indeterminada. Atelectasias bibasales